Tomografía computada de tórax
Hallazgos: Árbol tráqueo-bronquial principal permeable. Mínimo enfisema pulmonar. Aorta ascendente mide 40 mm. arteria pulmonar de calibre normal. En segmento lingular se observa un área de condensación nodular lobulada, asociada a pequeños focos de relleno alveolar adyacentes. También se observan focos nodulares de relleno alveolar en segmentos basales del LII. Nódulo de 5 mm en segmento medial del LM. No se observa derrame pleural. Algunos linfonodos mediastínicos aumentados de tamaño en ubicación prevascular. Corazón de tamaño normal.
Impresión: Foco de condensación de morfología nodular a izquierda, sugerente de un foco neumonico. Se sugiere controlar con TAC en 6 a 8 semanas para descartar una lesión subyacente. Pequeño nódulo pulmonar derecho, de naturaleza indeterminada.